TC de tórax
Descripción de hallazgos: Tráquea y bronquios principales permeables. Aumento en el tamaño del nódulo pulmonar solido en el segmento basal anteromedial, mide 11 mm (Previamente 8mm). Nódulo pulmonar sólido en segmento lingular inferior (Imagen 142), de similar tamaño. No han aparecido otros nódulos pulmonares. No se observan focos de condensación pulmonar. Atelectasias basales izquierdas. Múltiples nódulos pleurales bilaterales, estables en cuanto a su tamaño y número. La superficie pleural se observa engrosada, en especial en la base izquierda. Corazón de tamaño normal. Pericardio sin alteraciones. Se observan adenopatías mediastínicas. Habrá se han hecho evidente adenopatías hiliares izquierdas de hasta 9 mm en el eje menor. Similar tamaño de la adenopatía axilar anterior, mide 12 mm. Adenopatía cervical inferior izquierda de leve menor tamaño, medía 15 mm y mide 12 mm Lesiones líticas y blásticas en cuerpos y elementos posteriores vertebrales y en noveno arco costal izquierdo, que determinan fracturas patológicas en ceurpos vertebrales T8 y T12, sin cambios con respecto a lo observado en estudio previo. Reservorio de quimioterapia izquierdo, con extremo distal en vena innominada. Hernia hiatal.
Impresión diagnóstica: Nódulos pleurales de aspecto metastásico, estables en tamaño y número. Aparición de adenopatías hiliares izquierdas. Aumento de tamaño de un nódulo pulmonar basal izquierdo. Leve disminución de tamaño de adenopatía cervical inferior izquierda. Adenopatía axilar anterior izquierda, sin cambios. Múltiples metástasis óseas, estables.